Tomografía computada de tórax
Hallazgos: Tráquea y bronquios principales permeables. Moderado derrame pleural derecho, de mayor cuantía respecto a examen previo, asociado a atelectasia pasiva del lóbulo inferior derecho y parcial del lóbulo medio. Nódulos subpleurales, el más evidente medial posterior de 9 mm, posiblemente una adenopatía. Cambio de aspecto cicatricial en ambos ápices pulmonares, a izquierda con área de ocupación del espacio aéreo irregular con calcificaciones y uno de ellos nodular. No se observa condensación ni nódulos pulmonares. Corazón de tamaño normal. Pericardio sin alteraciones. Grandes vasos mediastínicos de calibre conservado, permeables. El tronco de la arteria pulmonar mide 26 mm. Adenopatías paracardiacas, de la cadena mamaria bilaterales, paratraqueal y axilar derecho hasta 18 mm, Adenopatías cervicales inferiores izquierdas. No se visualiza lesiones óseas destructivas. Vía venosa subclavia derecha con su extremo en vena cava superior.
Impresión: Moderado derrame pleural derecho, de mayor cuantía respecto al examen previo. Atelectasia pasiva completa del lóbulo inferior derecho y parcial del lóbulo medio. Nódulos subpleurales, con mayor probabilidad adenopatías parietales. Adenopatía paratraqueal, paracardiacas, cadenas mamarias y axilares derechas en el contexto de su patología de base.